Hallazgos:
Vía aérea principal permeable. No se observa condensaciones ni nódulos pulmonares sospechosos. Superficies pleurales sin alteraciones. Corazón de tamaño normal, no se observa derrame pericárdico. Grandes vasos mediastínicos de trayecto y calibre normal. No se observa adenopatías mediastínicas, hiliares ni axilares. Reservorio de quimioterapia en tejido subcutáneo de la pared torácica a derecha, con extremo de catéter en la unión cavo atrial. No se observa lesiones óseas destructivas. Cambios quirúrgicos de esófago - entero anastomosis, no se observa masas ni colecciones adyacentes.

Impresión diagnóstica:
Sin evidencia de diseminación secundaria.